Tomografía computada de tórax

Hallazgos:
Árbol traqueo-bronquial principal permeable. Pulmones adecuadamente insuflados, sin imágenes de condensación. Nódulo pulmonar sólido ubicado en el segmento superior del lóbulo inferior derecho, mide 4 mm (imagen 118). Banda atelectásica en el segmento medial del lóbulo medio. Superficies pleurales y pericardio sin alteraciones. Corazón de tamaño normal. Grandes vasos mediastínicos de trayecto y calibre normales. No se observa linfonodos mediastínicos aumentados de tamaño. No se observa lesiones óseas infiltrativas. Foco esclerótico en el cuerpo vertebral T12, posiblemente foco de enostosis.

Impresión:
Pequeño nódulo pulmonar del lóbulo inferior derecho, de naturaleza indeterminada.